TOMOGRAFÍA COMPUTADA DE TÓRAX
DESCRIPCIÓN DE HALLAZGOS: Árbol tráqueo bronquial principal permeable. Persiste el patrón de alteración pulmonar difusa, con áreas de retículo, vidrio esmerilado, quistes, bronquiectasias y bronquioloectasias más acentuadas en las bases ya descritas. No se observan focos de condensación. Nódulos pulmonares (dos) en el segmento apical del lóbulo superior derecho, el mayor de ellos de 5 mm, sin cambios respecto a estudio previo. Nódulo descrito en el lóbulo inferior izquierdo, mide 4 mm, sin cambios. Superficies pleurales y pericardio sin alteraciones. Silueta cardiaca aumentada de tamaño. Grandes vasos mediastínicos de calibre y trayecto normales. Algunas placas ateromatosas calcificadas en la aorta y coronarias. No se observan linfonodos mediastínicos mayor a 10 mm. Esqueleto torácico sin lesiones traumáticas ni destructivas.
IMPRESIÓN: Enfermedad pulmonar difusa, con elementos de fibrosis, estable Nódulos pulmonares de aspecto indeterminado, sin cambios.